INFORME DE TC DE TÓRAX

HALLAZGOS:
El lóbulo inferior izquierdo se encuentra prácticamente ocupado completamente por una masa de forma irregular, que mide aproximadamente 9 cm de diámetro mayor, presenta realce heterogéneo, con la inyección de contraste endovenoso y se asocia a una voluminosa masa de adenopatías confluentes en el hilio pulmonar izquierdo, región subcarinal y paraaórtica izquierda. Nódulo no calcificado en lóbulo superior izquierdo, segmento ápico posterior de 8 mm. Leve enfisema pulmonar. No observo derrame pleural. Árbol traqueo bronquial principal permeable, oclusión del bronquio lobar inferior izquierdo en relación a la masa ya descrita. Bronquiectasias quísticas centrales en segmento anterior del LSD, adyacente a ellas una imagen nodular de forma irregular, de 7 mm. que impresiona corresponder a impactación mucosa. Arteria pulmonar de calibre normal y permeable. Aorta torácica con acentuada ateromatosis del arco y porción descendente, mantiene calibre normal. Corazón de tamaño normal. Derrame pericárdico laminar. Hernia hiatal por deslizamiento. No se demostró lesiones óseas.

IMPRESIÓN:
Masa del lóbulo inferior izquierdo, compatible con neoplasia broncogénica. Nódulo del lóbulo superior izquierdo, compatible con implante secundario. Extenso compromiso nodal hiliar y mediastínico en relación a la masa descrita. Hernia hiatal. Ateromatosis aórtica. Bronquiectasias.